TC de tórax
Hallazgos: Árbol tráqueo-bronquial principal permeable. Pulmones bien insuflados, sin imágenes de condensación ni nódulos. Leves signos de enfisema centrolobulillar. No se observa derrame pleural. Grandes vasos mediastínicos de trayecto y calibre normal. Tronco de arteria pulmonar de 20 mm. Corazón de tamaño normal. No se observa linfonodos mediastínicos aumentados de tamaño. Reservorio de quimioterapia en subcutáneo de pared torácica izquierda, con extremo distal en vena cava superior.
Impresión: Sin hallazgos sugerentes de diseminación secundaria en el tórax. Leves signos de enfisema.